Hallazgos: Artefacto de movimiento en ambos lóbulos inferiores mayor a derecha. Vía aérea central permeable. Pulmones sin focos de condensación ni nódulos sospechosos. Pequeños nódulos calcificados con aspecto de granuloma en el lóbulo inferior izquierdo. Opacidad lineal de aspecto atelectásico basal izquierda. Superficies pleural y pericárdica sin alteraciones. Corazón de tamaño normal. Grandes vasos mediastínicos de trayecto y calibre normales. No se observan adenopatías mediastínicas ni hiliares. Esqueleto óseo sin lesiones destructivas. Marcados cambios degenerativos de la columna dorsal y lumbar, destacando prominentes osteofitos ántero-laterales.
Impresión: Examen sin evidencias de diseminación intratorácica de su patología de base.